TC de tórax
Descripción de hallazgos: Árbol traqueo-bronquial principal permeable. Engrosamiento bronquial. Moderado enfisema centrolobulillar y paraseptal, de predominio en lóbulos superiores y segmento superior de lóbulos inferiores. No se observa imágenes de condensación. Bandas atelectásicas basales bilaterales. Nódulos calcificados bilaterales de hasta 4 mm, benignos. No se observa nódulos sospechosos. Superficies pleurales y pericardio sin alteraciones. Corazón de tamaño normal. Dilatación de la mama izquierda la arteria pulmonar, inespecífica. Restantes vasos mediastínicos de trayecto y calibre normales. Placas cálcicas en cayado, aorta descendente y arteria subclavia izquierda. Signos de trombosis venosa crónica yugular izquierda. No se observa linfonodos mediastínicos ni axilares aumentados de tamaño. Esqueleto torácico sin lesiones infiltrativas ni traumáticas evidentes Calcificaciones puntiformes bilaterales en relación a tejido mamario.
Impresión: Examen sin hallazgos sugerentes de diseminación torácica de tumor primario conocido. Moderado enfisema pulmonar. Trombosis crónica yugular izquierda. Ateromatosis cálcica de aorta y vasos supraaórticos.